TOMOGRAFÍA COMPUTADA DE TÓRAX
DESCRIPCIÓN DE HALLAZGOS: Árbol traqueo-bronquial principal permeable, con tubo endotraqueal situado a 27 mm de la carina. Imagen de condensación del segmento superior del lóbulo inferior izquierdo, no presente en estudio previo. Focos de condensación y atelectasia bibasales de leve menor tamaño, asociado a bandas atelectásicas. Derrame pleural bilateral leve, de menor cuantía que en estudio anterior. Pericardio sin alteraciones. Corazón impresiona aumentado de tamaño. Tronco de arteria pulmonar, mide 31 mm. Linfonodos mediastínicos levemente aumentados de tamaño. Glándula tiroides aumentada de tamaño, de similares características que en examen previo. Catéter venoso derecho con extremo distal en vena cava superior. Sonda enteral con extremo distal en estomago. Estructura ósea sin lesiones destructivas o infiltrativas.
IMPRESIÓN: Atelectasias y condensaciones bibasales, de leve menor tamaño. Foco de condensación en el LSI que no estaba presente en estudio previo. Leve derrame pleural bilateral. Leve aumento de calibre del tronco de la arteria pulmonar. Cardiomegalia.